TOMOGRAFÍA COMPUTADA DE TÓRAX
HALLAZGOS: Parénquima pulmonar muestra bronquiectasias cilíndricas en los lóbulos medio, língula y en el LII, algunos de ellos asociados a impactación mucosa, acompañando a numerosos nódulos centrolobulillares con morfología de árbol en brote. El LII se observa atelectásico con imágenes de ocupación central que en parte corresponde a bronquiocele. Areas de menor atenuación en el parénquima por obstrucción de la vía aérea distal. No se observan linfonodos mediastínicos aumentados de tamaño. Corazón de tamaño normal. Pericardio sin alteraciones. Grandes vasos mediastínicos de trayecto y calibre normal. No se observa derrame pleural. Esqueleto torácico sin lesiones destructivas.
IMPRESIÓN DIAGNÓSTICA: Bronquiectasias cilíndricas y quísticas en el lóbulo medio, língula y lóbulo inferior izquierdo, con atelectasia de este último, y signos de bronquiolitis infecciosa. Cambios obstructivos de la vía aérea distal.